Descripción de hallazgos:
Árbol tráqueo-bronquial principal permeable. Escasas secreciones traqueales. Pulmones sin imágenes de condensación. Persiste sin cambios el nódulo sólido de 7 mm en el segmento basal lateral del LII (imagen 261). Pequeños nódulos calcificados derechos, benignos. No han aparecido nuevos nódulos. Las escasas opacidades reticulares asociadas a vidrio esmerilado bibasales y bronquiolectasias por tracción de los segmentos mediales de los lóbulos inferiores, no han variado significativamente y presenta idéntica distribución. Mínimo enfisema paraseptal, sin cambios. Corazón aumentado de tamaño, por leve dilatación de las aurículas. Grandes vasos mediastínicos de calibre y trayecto normales. No se observa linfonodos mediastínicos aumentados de tamaño. Pequeños linfonodos hiliares bilaterales de hasta 5 mm. Cambios post-quirúrgicos de anastomosis esófago- enteral. Esqueleto óseo sin lesiones infiltrativas ni traumáticas evidentes. Imagen nodular ovalada de baja densidad (-17 UH) retrocrural derecha, de 15 x 17 mm, en continuidad con el conducto torácico, impresiona corresponder a la cisterna del quilo.

Impresión diagnóstica:
Nódulo pulmonar del lóbulo inferior izquierdo, inespecífico y sin variaciones. Resto del estudio sin cambios significativos.